Hallazgos:
Vía aérea principal permeable. Engrosamiento de las paredes bronquiales. Foco de condensación que compromete el segmento apicoposterior del LSI y la língula, con colección líquida bien delimitada en su espesor de 23 x 21 x 29 mm (ejes transverso, anteroposterior y cefalocaudal), y marginado por vidrio esmerilado, que se delimita respetando la cisura. No hay evidencia de sangrado activo. Nódulos pulmonares bilaterales sin cambios. Leve derrame pleural izquierdo, con atelectasia parcial pasiva del LII. Dilatación de la AI. Pericardio fino. Calcificaciones coronarias y del plano valvular aórtico. Aorta tortuosa y de calibre normal. No se observa flap de disección, hematoma ni pseudoanerismas. Ateromatosis aórtica y de troncos supraaórticos. Placas de ateroma predominantemente blandas que estenosan significativamente el origen de la arteria subclavia derecha y del tercio proximal de la subclavia izquierda (70-80% aprox). Tronco de la arteria pulmonar mide 24 mm. No se observa adenopatías mediastínicas. Hernia hiatal con ascenso de fondo y cuerpo gástrico al tórax. Marcados cambios degenerativos multisegmentarios de columna dorsal, con leve acuñamiento anterior de T11, sin cambios. Cicatrices renales izquierdas, sin cambios.

Impresión:
Sin evidencia de sangrado activo. Foco de condensación izquierdo con colección líquida en su espesor sugerente de absceso. Leve derrame pleural izquierdo, con atelectasia pasiva parcial del LII. Extensa ateromatosis aortocoronaria y supraaórtica, con placas de aspecto inestable que estenosan significativamente arterias subclavias. Dilatación auricular izquierda. Degeneración esclerótica valvular aórtica. Resto sin cambios significativos que consignar.